Tomografía computada de tórax
Hallazgos: Vía aérea principal permeable. No se observan imágenes de condensación. No se observa neumotórax ni derrame pleural. Corazón de tamaño normal. Grandes vasos mediastínicos de calibre normal. No se observan linfonodos mediastínicos aumentados de tamaño. Esqueleto torácico sin lesiones traumáticas evidentes.
Impresión: Examen sin hallazgos patológicos.